Informe de TC de tórax

Hallazgos:
Tráquea y bronquios principales permeables, de calibre y trayecto conservado. Grandes vasos mediastinicos de calibre y trayecto normales. Adenopatias subcarinal y paratraqueal izquierda, mal definida, que sugiere compromiso extracapsular. Adenopatia hiliar derecha de 18 mm de diámetro menor. Cambios postquirúrgicos de mastectomía derecha. En el segmento basal anterior derecho, contactando con la superficie pleural, se observa una masa irregular, con algunos bordes espiculados, que mide 33 x 21 mm en sus ejes axiales mayores. Esta presenta un nodulo satelite que mide 13 x 10 mm. Nodulo espiculado apical derecho, de 8 mm. Nodulo de contornos irregulares de 8 mm en segmento lingular superior. Dos nodulos calcificados en segmento apico posterior del lobulo superior izquierdo de 7 mm, de aspecto cicatricial. Corazón de tamaño normal. No se observa derrame pericárdico. No se observa derrame pleural ni neumotórax. En examen en ventana ósea no evidencia lesiones líticas ni blásticas. Cambios degenerativos multisegmentarios en columna dorsal.

Impresión:
Control de Ca de mama. Masa pulmonar del lobulo inferior derecho y nodulos pulmonares bilaterales, compatibles con lesiones secundarias. Adenopatías hiliares derechas y mediastinicas.